Descripción de hallazgos:
Tráquea y bronquios permeables, de calibre normal. Parénquima pulmonar sin focos de condensación ni nódulos. No se observa derrame pleural. Grandes vasos de trayecto y calibre conservado. Corazón de tamaño normal. Pericardio sin alteraciones. Linfonodos hiliares y mediastínicos normales.

Impresión:
Examen sin hallazgos sugerentes de diseminación secundaria en el tórax.